Tomografía computada de tórax

Hallazgos:
Árbol traqueo-bronquial principal permeable. Compresión y oclusión de estructuras broncovasculares segmentarias y subsegmentarias basales derechas dadas por nódulo pulmonar sólido y lesión focal hepática. Múltiples nódulos pulmonares bilaterales, de distribución al azar, compatible con metástasis, que este control algunas impresionan de leve mayor tamaño, pero no más de 1 a 2 mm. Enfisema centrolobulillar y paraseptal bilateral de predominio en lóbulos superiores. No se observa derrame pleural ni pericárdico. Corazón y grandes vasos mediastínicos sin variaciones. Persiste aumento del calibre de la arteria pulmonar, mide 32 mm. Ateromatosis calcificada aortocoronaria y de vasos supraaórticos y pequeña dilatación sacular del arco aórtico. Adenopatías hiliares bilaterales, sin cambios significativos de tamaño. Signos óseos de hiperparatiroidismo secundario. Nódulo tiroideo hipodenso de 19 mm en el lóbulo derecho. Resto del examen sin cambios significativos.

Impresión:
Mínimo aumento de tamaño en los nódulos pulmonares. Resto del examen sin cambios significativos.